HALLAZGOS:
Árbol traqueo-bronquial principal permeable. No se observa focos de condensación ni nódulos sospechosos. Bandas atelectásicas bibasales, mayores a derecha, que revierte parcialmente en prono. Superficies pleurales y del pericardio sin alteraciones. Corazón de tamaño normal. Ateromatosis aórtica y coronaria. Grandes vasos mediastínicos de calibre conservado. No se observan linfonodos mediastínicos mayores de 10 mm. En el esqueleto torácico no se observan lesiones destructivas.

IMPRESIÓN:
Examen sin signos de diseminación torácica. Ateromatosis aórtica y coronaria.